HALLAZGOS:
Tráquea y bronquios fuentes de trayecto y calibre conservado, permeables No se observan linfonodos mediastínicos, hiliares ni axilares mayores de 10 mm. Corazón de tamaño normal. Estructuras vasculares mediastínicas sin alteraciones; pequeñas placas ateromatosas calcificadas en el cayado aórtico. Volúmenes pulmonares conservados. Ténues áreas de atenuación en patrón en mosaico, en ambos campos pulmonares, de predominio en lóbulo inferior izquierdo, asociado a leve dilatación bronquial, lo que pudiese traducir signos de bronquiolitis constrictiva. No hay cambios en el número (2) y tamaño de los pequeños nódulos pulmonares en control, visibles en los segmentos anterior del lóbulo superior derecho y medial del lóbulo medio (miden en promedio 2 mm). Pequeña banda ateléctasica en la língula. El resto del parénquima pulmonar, no demuestra otros nuevos hallazgos relevantes que consignar. No hay signos de neumotórax ni derrame pleural. Incidentalmente, en cortes tomográficos bajos, se observa engrosamiento nodular hipodenso del la glándula suprarrenal izquierda, compatible con adenoma, que mide 13 mm.

IMPRESIÓN:
Los hallazgos descritos en el parénquima pulmonar pudiesen traducir signos de bronquiolitis constrictiva. Pequeño adenoma de glándula suprarrenal izquierda.